TC DE TÓRAX

HALLAZGOS:
Vía aérea principal permeable. No se observa focos de condensación ni nódulos. Bandas atelectásicas bibasales, mayores a izquierda. No se observa derrame pleural. Grandes vasos mediastínicos permeables y de calibre normal. Placas de ateroma parietales aórticas calcificadas. Corazón de tamaño normal. Calcificaciones en arterias coronarias. Mínima cantidad de líquido pericárdico. No se observa adenopatías. Tiroides aumentada de tamaño, con nódulos bilaterales. Esqueleto torácico sin lesiones infiltrativas o traumáticas. Cambios degenerativos vertebrales, mayores en columna cervical inferior. Calcificaciones perihumerales bilaterales. Neumorraquis.

IMPRESIÓN DIAGNÓSTICA:
Sin evidencias de diseminación secundaria. Ateromatosis aortocoronaria. Bocio nodular